Informe de TC de tórax
Hallazgos: Tráquea y bronquios principales permeables. Engrosamiento parietal bronquial basal de predominio derecho con algunas impactaciones mucosas. No se observa imagen de condensación ni nódulos mayores de 5 mm. Opacidades reticulares subpleurales posteriores, de mayor magnitud en lóbulos inferiores. Pueden estar en contexto de fenómenos hipoventilatorios. Áreas de vidrio esmerilado y atelectasias subsegmentarias bibasales. Corazón de tamaño aumentado. Pericardio sin alteraciones. Dilatación de la raíz de la aorta y del tronco de la arteria pulmonar. Ateromatosis calcificada aórtica, de vasos supraaórticos y coronaria. No observo neumotórax ni derrame pleural. No se aprecian linfonodos mediastínicos aumentado de tamaño. Esqueleto torácico sin lesiones traumáticas ni destructivas evidentes.
Impresión: Corazón de tamaño aumentado. Ateromatosis aórtica, de vasos supraaórticos y coronaria. Aumento del calibre del tronco de la arteria pulmonar que puede estar en el contexto de hipertensión pulmonar.